Tomografía computada de tórax

Hallazgos:
Árbol tráqueo-bronquial principal permeable. Grandes vasos mediastínicos de trayecto y calibre normal, con algunas placas cálcicas en arco aórtico. Pulmones bien insuflados, sin imágenes de condensación. Nódulo pulmonar calificado de 4 mm en el segmento posterior del lóbulo superior derecho. Nódulo en relación a la cisura izquierda de 5 mm. No se observa derrame pleural. No se observa linfonodos mediastínicos aumentados de tamaño. Corazón de tamaño normal. No se observa derrame pericárdico. Esófago dilatado con engrosamiento sospechos de lesión neoplásica a nivel del cardias.

Impresión:
Nódulo pulmonar calcificado y en relación a la cisura izquierda, de características benignas. Dilatación del esófago, con imagen sospechosa de lesión neoplásica a nivel del cardias.